TC de tórax

Descripción de hallazgos:
Examen técnicamente adecuado, con buena opacificación de la arteria pulmonar y sus ramas. Se observa reflujo venoso del medio de contraste hacia venas hepáticas en fase arterial. Se observan defectos de llene a nivel de la rama interlobar derecha y rama segmentaria del segmento basal anterior y basal lateral derechos, compatible con trombos. Tronco de la arteria pulmonar aumentado de diámetro, mide de 36 mm. Cámaras cardiacas aumentadas de tamaño, con relación VD/VI mayor a 1. No se observan linfonodos mediastínicos aumentados de tamaño. Superficies pleurales y pericardio sin alteraciones. Árbol traqueo-bronquial principal permeable. Pulmones regularmente insuflados, se observan focos de condensación en segmentos anterior y posterior del LID, asociado a opacidades en vidrio esmerilado basales bilaterales y pequeñas bandas de aspecto atelectásico subsegmentarias basales bilaterales. No se observan nódulos. Ateromatosis cálcica de la aorta y arterias coroarias. Incidentalmente se observan a nivel de la vesícula biliar dos cálculos calcificados de hasta 3,4 cm. Nefrolitiasis izquierda no obstructiva.

Impresión:
Hallazgos compatibles con tromboembolismo pulmonar asociado a signos de sobrecarga ventricular de acuerdo a lo descrito. Dilatación del tronco de la arteria pulmonar que puede estar en contexto de hipertensión pulmonar. Opacidades en vidrio esmerilado basales bilaterales asociado a pequeños focos de consolidación pulmonar. Cardiomegalia asociada a signos de insuficiencia cardiaca derecha. Colelitiasis. Nefrolitiasis renal izquierda no obstructiva. Ateromatosis cálcica de la aorta y de arterias coronarias.